TC de tórax

Hallazgos:
Traquea y bronquios principales permeables. En el lóbulo superior derecho se observa un nódulo de 6 mm. y en el lóbulo medio un nódulo de 3 mm., ambos sin variaciones al comparar con estudio previo. Nódulos pulmonares derechos calcificados. No se observan focos de condensación ni signos de enfermedad intersticial. Grandes vasos de calibre normal. Arteria subclavia derecha aberrante como variante anatómica. Ateromatosis aórtica y de arterias coronarias. En el territorio vascular pulmonar no se observan defectos de llene que sugieran tromboembolismo actual. Linfonodos hiliares y mediastínicos de tamaño conservados. Linfonodos calcificados. Vía venosa con extremo en vena cava superior. Corazón de tamaño normal. Nódulo tiroideo izquierdo de 1,2 cm de diámetro.

Impresión diagnóstica:
Pequeños nódulos pulmonares derechos, sin cambios al comparar con estudio previo. Ateromatosis aórtica y de arterias coronarias. Nódulo tiroideo izquierdo.